TOMOGRAFÍA COMPUTADA DE TÓRAX
DESCRIPCIÓN DE HALLAZGOS: Los nódulos pulmonares permanecen estables en tamaño aunque algunos de ellos se observan menos definidos que en el estudio anterior. El lóbulo de mayor tamaño ubicado en el segmento basal lateral mide 1,3 cm y no presenta cambios significativos. La lesión costal derecha impresiona de menor tamaño, mide 6,7 x 2,1 cm. Las adenopatías medíastinicas permanecen estables y algunas muestran una discreta disminución de su diámetro no mayor de 2 mm. Corazón de tamaño normal.
IMPRESIÓN: Ca renal en control con estabilidad de las lesiones pulmonares y adenopatías mediastínicas. Leve disminución del diámetro de la lesión costal derecha.